Descripción de hallazgos:
Árbol traqueo-bronquial principal permeable, con engrosamiento bronquial difuso. Severa distorsión de la arquitectura pulmonar, caracterizado por presencia de panalización con gradiente apico-basal de predominio subpleural, bronquiectasias cilíndricas y bronquiectasias y bronquielectasias por tracción, sin cambios significativo al comparar con tomografía previa. Persiste n las opacidades nodulares basales bilaterales, sin cambios significativos. No han aparecido nuevos im{agenes sugerentes de condensación. No se observa derrame pleural. Pericardio sin alteraciones. Corazón de tamaño normal. Grandes vasos mediastínicos de trayecto y calibre normales. Ateromatosis cálcica de la aorta, arterias coronarias y vasos supra-aórticos. Linfonodos mediastínicos menores de 10 mm, sin cambios. Cambios degenerativos de la columna dorsal y acuñamiento anterior del cuerpo vertebral de T11.

Impresión diagnóstica:
Extensa fibrosis pulmonar intersticial con patrón UIP, sin cambios significativos respecto a examen previo.